Tomografía computada de tórax
Descripción de hallazgos: Examen técnicamente limitado por artefactos de endurecimiento del haz e hipoinsuflación, con aceptable opacificación de la arteria pulmonar y sus ramas principales y segmentarias. No se observan defectos de llene en el árbol arterial pulmonar compatibles con trombos. Tronco de la arteria pulmonar de 22 mm de diámetro. Cámaras cardiacas de tamaño conservado, con relación VD/VI < 1. Aumento relativo de diámetro de la aorta ascendente, con diámetro de 4,5 cm. Aorta descendente elongada. Ateromatosis aórtica calcificada. No se observan linfonodos mediastínicos aumentados de tamaño. Atelectasia pasiva parcial de ambos lóbulos inferiores. Derrame pleural bilateral mayor a derecha. Pericardio sin alteraciones. Árbol traqueo-bronquial principal permeable. Pulmones sin imágenes de condensación. Esqueleto torácico sin evidencia de lesiones traumáticas. Sonda enteral con extremo distal avanzada hacia estómago.
Impresión: Examen técnicamente limitado, sin evidencias de tromboembolismo pulmonar según lo descrito. Derrame pleural bilateral mayor derecha. Atelectasia pasiva de ambos lóbulos inferiores.